Tomografía computada de tórax

Hallazgos:
Árbol tráqueo-bronquial permeable. Pulmones bien insuflados, sin imágenes de condensación. Nódulo pulmonar sólido con centro lúcido adosado a la cisura en el segmento posterior del lóbulo superior izquierdo de 5 mm, sin cambios al comparar con tomografías previas disponibles desde el año 2013 (imagen 78). No se observan otros nódulos pulmonares mayores de 3 mm. No se observa derrame pleural. Pericardio sin alteraciones. Grandes vasos mediastínicos de trayecto y calibre normal. Corazón de tamaño normal. Calcificaciones en vasos coronarios izquierdos. No se observan linfonodos mediastínicos ni axilares aumentados de tamaño. Linfonodos hiliares izquierdos calcificados. Esqueleto torácico sin lesiones destructivas ni infiltrativas evidentes.

Impresión:
Nódulo pulmonar izquierdo sin cambios respecto a estudios previos desde el año 2013. Dado su comportamiento impresiona benigno. Ateromatosis coronaria.